Informe de TC de tórax
Hallazgos: Se logra adecuado contraste a nivel de arteria pulmonar y ramas segmentarias. Defecto de llene compatible con un trombo en la rama del segmento basal posterior del lóbulo inferior derecho. Arteria pulmonar a nivel de la bifurcación de calibre normal, mide 23mm. Cámaras cardiacas de tamaño normal, sin desviación de septo y con relación VD/VI menor a 1. Árbol tráqueo-bronquial principal permeable. Grandes vasos mediastínicos de trayecto y calibre normal. Bandas atelectásicas en ambas bases pulmonares con imagen de condensación periférica en el segmento basal posterior del lóbulo inferior derecho. No se observa derrame pleural. No se observa linfonodos mediastínicos aumentados de tamaño.
Impresión diagnóstica: Tromboembolismo pulmonar de rama segmentaria del lóbulo inferior derecho. Condensación atelectasica periférica del lóbulo inferior derecho. Considerar infarto hemorragico en evolución. Bandas atelectásicas bibasales.